Descripción de hallazgos:
Se observa banda densa compatible con secuela de neumonitis actínica en el lóbulo superior izquierdo el cual además presenta una discreta pérdida de volumen. En el segmento apical del lóbulo superior derecho se observa un nódulo de 5 mm de diámetro sin cambios con respecto a tomografía previa del año 2007. El árbol traqueo bronquial principal se observa permeable. Las estructuras vasculares mediastínicas no presentan alteración. No se observa linfonodos mediastínicos aumentados de tamaño. Cámaras cardíacas de tamaño normal. No se observa derrame pericárdico. Extensa lesión mixta (componente lítico y blástico) en el tercio proximal del cuerpo esternal compatible con metástasis.

Impresión:
Pequeño nódulo pulmonar del lóbulo superior derecho, sin cambios con respecto a tomografía previa de 3 años atrás. Metástasis esternal. Secuelas de neumonitis actínica en el lóbulo superior izquierdo.